Tomografía computada de tórax

Hallazgos:
Aorta torácica de calibre y trayecto conservados en todos sus segmentos, sin flap de disección ni formaciones aneurismáticas. Las medidas de la aorta son las siguientes: • Anillo valvular: 24 mm • Región sinusal: 37 mm • Unión sino-tubular: 34 mm • Aorta ascendente: 37 mm Tronco de la arteria pulmonar de 29 mm de diámetro. No se identifican defectos de llenado en el árbol arterial compatibles con trombos. Corazón de tamaño normal. Leve derrame pericárdico, bolsillo mayor de 15 mm. No se observa linfonodos mediastínicos ni hiliares aumentados de tamaño. Superficies pleurales sin alteraciones. No se identifica derrame pleural. Árbol traqueo-bronquial principal permeable. No se observan imágenes condensación. Pequeño nódulo de 3 mm en segmento lateral del lóbulo medio (imagen 174). No se observa nódulos de aspecto sospechoso. Esqueleto torácico sin lesiones de aspecto agresivo. Cambios degenerativos de columna dorsal. Aumento de tamaño tiroideo. Quistes de aspecto simple en el lóbulo caudado de 28 mm y en ambos riñones, de hasta 23 mm.

Impresión:
Examen sin evidencia de síndrome aórtico agudo. Leve derrame pericárdico. Bocio.